TC DE TÓRAX
HALLAZGOS: Examen técnicamente adecuado, con buena opacificación de la arteria pulmonar y sus ramas. No se observan defectos de llene en el árbol arterial pulmonar compatibles con trombos. Tronco de la arteria pulmonar de 25 mm de diámetro. Cámaras cardiacas de tamaño conservado, con relación VD/VI < 1. Placas ateromatosas calcificadas en el arco aórtico, en la aorta descendente y en los vasos supraaórticos. No se observan linfonodos mediastínicos aumentados de tamaño. Superficies pleurales y pericardio sin alteraciones. Árbol traqueo-bronquial principal permeable. Pulmones adecuadamente insuflados, sin imágenes de condensación. Nódulo de 5 mm en el segmento posterior del LSD. Esqueleto torácico sin lesiones. Hernia hiatal.
IMPRESIÓN DIAGNÓSTICA: Examen sin evidencias de tromboembolismo pulmonar. Ateromatosis aórtica y de vasos supraaórticos. Nódulo pulmonar en el LSD de naturaleza indeterminada. Hernia hiatal.